Informe de TC de tórax
Hallazgos: Árbol tráqueo-bronquial principal permeable. Grandes vasos mediastínicos de configuración y calibre habitual. Pulmones adecuadamente insuflados. Áreas parcheadas de vidrio esmerilado en el lóbulo superior derecho. Pequeñas opacidades en los ápices pulmonares, inespecíficas. No hay evidencia de derrame pleural ni neumotórax. Linfonodos mediastínicos de tamaño dentro de límite normal. Corazón de tamaño normal sin signos de derrame pericárdico
Impresión diagnóstica: Las opacidades en vidrio esmerilado son un hallazgo inespecífico, dado el antecedente clínico pueden corresponder a focos de hemorragia alveolar. Se sugiere controlar para determinar evolución.